Descripción de hallazgos: Árbol tráqueo-bronquial principal permeable. Área en vidrio esmerilado que compromete casi la totalidad del l LII. Discretas densidades reticulares basales derechas, posiblemente dadas por hipoventilación. No se observan nódulos de aspecto sospechoso. Superficie pleural y pericárdica sin alteraciones. Grandes vasos mediastínicos de trayecto y calibre normal. Corazón de tamaño normal. Las arterias bronquiales presentan calibre normal. No se observa linfonodos mediastínicos aumentados de tamaño. Esqueleto óseo sin lesiones destructivas.
Impresión diagnóstica: Opacidad en vidrio esmerilado en el LII, dados los antecedentes, considerar una hemorragia alveolar o un origen inflamatorio infeccioso.